Tomografía computada de tórax
Descripción de hallazgos: Árbol traqueo-bronquial principal permeable, con leve engrosamiento bronquial difuso bilateral. Pulmones adecuadamente insuflados, sin imágenes de condensación. Nódulo pulmonar sólido en el segmento posterior del lóbulo superior derecho, mide 5 mm (imagen122). Moderado enfisema centrolobulillar y paraseptal bilateral de predominio en ambos lóbulos superiores, asociado a bulas subpleurales apical derecha. Superficies pleurales y pericardio sin alteraciones. Corazón de tamaño normal. Grandes vasos mediastínicos de trayecto y calibre normales. Se observan algunos linfonodos mediastínicos de tamaño conservado, el mayor de ellos de 8 mm de ancho paratraqueal inferior derecho. No se observan lesiones óseas infiltrativas. Espondilosis dorsal. Cambios postquirúrgicos en fosa renal izquierda.
Impresión: Nódulo pulmonar sólido derecho inespecífico. Moderado enfisema pulmonar.